Hallazgos: Tráquea y bronquios principales permeables. En este examen no se observa neumotórax y el tubo de drenaje pleural ha sido retirado. En ambos campos pulmonares persisten opacidades parcheadas en vidrio esmerilado y áreas de relleno alveolar , de las cuales el foco de condensación del segmento anterior del lóbulo superior derecho ha disminuido de tamaño. Derrame pleural bilateral de mayor cuantía que en examen previo, mayor a izquierda, asociado a fenómenos atelectásicos de segmentos posteriores de ambos lóbulos inferiores. Ha aparecido un foco de condensación en el segmento superior del lóbulo inferior izquierdo e imágenes de condensación en la periferia de segmentos basales del lóbulo inferior izquierdo, este ultimo podría corresponder a condensación atelectasica pasiva secundaria a derrame pleural.